Hallazgos: Tráquea con morfología en vaina de sable. Tráquea y bronquios principales permeables. Opacidad de relleno alveolar extensa que compromete el lóbulo inferior izquierdo, con pequeñas cavidades aéreas en su interior, que puede representar espacios enfisematosos aunque no se puede descartar cavitación. Derrame pleural izquierdo laminar. Enfisema pulmonar severo bilateral homogéneo. Pequeños nódulos inferiores a 5 mm en lóbulo inferior derecho (imagen 200, 246). Poliadenopatías mediastínicas paratraqueales y subcarinales no confluentes hasta 10 mm. Aorta y arteria pulmonar de calibre normales. No observo derrame pericárdico.
Impresión diagnóstica: Extensa opacidad de relleno alveolar en el lóbulo inferior izquierdo, como primera posibilidad plantea un foco neumónico, pequeños espacios enfisematosos o bien de cavitación en su interior, de cuerda con valoración clínica se sugiere controlar con tomografía computada en 4 a 6 semanas, idealmente estudio contrastado para valorar evolución. Leve derrame pleural izquierdo. Pequeño nódulo pulmonar de aspecto indeterminado. Enfisema pulmonar severo. Poliadenopatías mediastínicas posiblemente reactivas.